INFORME DE TC DE TÓRAX

HALLAZGOS:
Esofagectomía con signos de ascenso gástrico, sin engrosamientos a este nivel. No observo adenopatías mediastínicas hiliares ni supraclaviculares. La tráquea y la vía aérea central son permeables. Pequeños nódulos pulmonares de hasta 3 mm, más abundantes en el campo pulmonar izquierdo, sin variación respecto a estudio previo.

IMPRESIÓN:
Nódulos pulmonares indeterminados, estables.